TOMOGRAFÍA COMPUTADA DE TÓRAX
HALLAZGOS: Se obtuvo adecuada opacificación del territorio arterial pulmonar, valorable hasta nivel subsegmentario. El tronco y la arteria pulmonar es de calibre normal. Las ramas principales intrapulmonares hasta el nivel subsegmentario son permeables, sin imágenes que sugieran la presencia de trombos. En el parénquima pulmonar no se demuestra areas de condensacion, hay leve enfisema. No se observa derrame pleural. La aorta torácica es de calibre normal, ateromarosis aortocoronaria moderada. Corazón de tamaño normal, en relación al ventrículo derecho - ventrículo izquierdo menor a 1, no hay alteraciones pericardicas. Gruesa calcificación mamaria bilateral.
IMPRESIÓN: Examen sin evidencia de trombo embolismo pulmonar actual. Ateromatosis cálcica aórtica. Leve enfisema.